Tomografía computada de tórax

Descripción de hallazgos:
Artefactos de movimiento respiratorio que deterioran la calidad de imagen. Árbol traqueo-bronquial principal permeable. Secreciones en tráquea y bronquio principal derecho. Múltiples focos de condensación y opacidad en vidrio esmerilado en lóbulos inferiores así como en menor cuantía en el lóbulo medio y la língula. No se observan nódulos pulmonares sospechosos. Enfisema centroacinar leve. Derrame pleural laminar bilateral. Pericardio sin alteraciones. Corazón de tamaño normal. Extensas calcificaciones en vasos coronarios. Grandes vasos mediastínicos de calibre y trayecto conservado. Extensas placas cálcicas en aorta y vasos supraaórticos. Adenopatía sub-aortica y paratraqueal inferior derecha de hasta 10 mm de diámetro menor. Fractura antigua consolidada del 8º arco costal posterior izquierdo.

Impresión diagnóstica:
Múltiples focos de condensación y opacidad en vidrio esmerilado bilaterales de predominio en lóbulos inferiores, de posible origen inflamatorio - infeccioso. Derrame pleural laminar bilateral. Ateromatosis aorto coronaria y de vasos supraaórticos. Leve enfisema pulmonar.